TC de tórax
Hallazgos: Vía aérea principal permeable. Leve engrosamiento bronquial bilateral. Leve ascenso del hemidiafragma izquierdo. No se observan imágenes de condensación. Tenues opacidades retículo nodulares en la periferia del lóbulo inferior derecho. Nódulo pulmonar subsólido de 7 mm en el segmento superior del lóbulo inferior izquierdo, que no ha variado de tamaño respecto a estudio previo. No se observa derrame pleural ni neumotórax. Grandes vasos mediastínicos de trayecto y calibre conservados, con extensas placas de ateroma parietales aórticas y en troncos supraaórticos. Corazón de tamaño normal. Extensas calcificaciones en arterias coronarias. Signos de cirugía de revascularización miocárdica. Linfonodos mediastínicos de tamaño normal. Alambres de cerclaje esternales continuos.
Impresión diagnóstica: Nódulo subsólido del lóbulo inferior izquierdo sin cambios de tamaño respecto a examen de 2011. Pequeños nódulos pulmonares bilaterales de naturaleza indeterminada, sin variaciones. Algunos signos inflamatorios bronquiales. Extensa ateromatosis cálcica aórtica, de troncos supraaórticos y de arterias coronarias.